Descripción de hallazgos: Árbol traqueo-bronquial principal permeable. No se observan imágenes de condensación. Nódulo apical derecho (imagen 38) de 5 mm, sin cambios respecto a exámenes previos. No hay aparición de nuevos nódulos. Cambios postquirúrgicos en lóbulo inferior izquierdo sin cambios. Corazón de tamaño normal. No se observa derrame pleural ni pericárdico. Grandes vasos mediastínicos de calibre y trayecto normales, permeables. No se observan linfonodos mediastínicos aumentados de tamaño. Reservorio de quimioterapia en pared toráxica supero-izquierda. Catéter con extremo distal en vena cava superior. Esqueleto torácico sin lesiones óseas destructivas.
Impresión diagnóstica: Nódulo apical derecho sin cambios respecto a exámenes previos. Cambios post quirúrgicos en lóbulo inferior izquierdo.